Informe de TC de tórax
Hallazgos: Cambios quirúrgicos de switch arterial y en el septo interventricular. Válvula aórtica bicúspide funcional. Raíz aórtica dilatada, con medidas aproximadas de: plano valvular 31 x 41 mm, región sinusal 51 x 44 mm y unión seno tubular 25 x 28 mm. Aorta ascendente de calibre conservado, sin alteraciones parietales significativas. Arco aórtico izquierdo, de calibre normal. Aorta descendente de calibre conservado. Las medidas aproximadas son: aorta ascendente máximo hasta 28 mm, aorta descendente proximal 20 mm, aorta descendente en tercio medio 17 mm y 16 mm a nivel del diafragma. No se identifican flaps de disección ni imágenes de hematomas intramurales. Troncos vasculares supraaórticos de configuración habitual, permeables y de calibre normal. Corazón aumentado de tamaño, con severa dilatación del ventrículo izquierdo. Adelgazamiento de la pared inferoseptal y anterior del tercio apical del VI y leve dilatación aneurismática. Pericardio fino, sin derrame. El borde posterior del esternón contacta la pared del ventrículo derecho y parte de su tracto de salida. Tráquea y bronquios principales permeables. No se observan adenopatías mediastínicas ni hiliares. Parénquima pulmonar sin alteraciones significativas. No se observa derrame pleural. Esqueleto torácico sin lesiones agresivas evidentes.
Impresión: Status post switch arterial. Dilatación de la raíz aórtica. Cardiomegalia con severa dilatación del ventrículo izquierdo.